TC DE TÓRAX

HALLAZGOS:
Árbol tráqueo-bronquial principal permeable. Han aparecido pequeños nódulos bien delimitados en ambos campos pulmonares, con mayor compromiso en las regiones medias y superiores y de leve mayor cuantía a derecha. Es difícil precisar si su distribución es al azar o perilinfática. No hay imágenes de condensación, densidades en vidrio esmerilado, engrosamiento de la pared bronquial ni bronquiectasias. Densidades reticulares irregulares periféricas en ambos lóbulos superiores, de aspecto cicatricial, sin cambios. Adenopatías subcarinales de hasta 16 mm con centro hipodenso y adenopatías cervicales, sin cambios. Adenopatías paratraqueales derechas de hasta 14 mm, de similar mayor tamaño que estudio anterior. No se observa derrame pleural. Corazón de tamaño normal. Leve cantidad de líquido pericárdico, sin cambios. Grandes vasos mediastínicos de trayecto y calibre normales. Cáteter de QMT con extremo distal en vena cava superior.

IMPRESIÓN:
Incontables micronódulos pulmonares, que pueden corresponder a una enfermedad granulomatosa (reacción sarcoidea o TBC) o eventualmente a un compromiso secundario de su enfermedad. Adenopatías mediastínicas y cervicales inferiores de similar tamaño que en estudio previo.